TC de tórax

Descripción de hallazgos:
Árbol traqueo-bronquial principal permeable, con algunas secreciones en la tráquea. No se observan imágenes de condensación. Persiste atelectasia subsegmentaria del segmento anterobasal del LII. Nódulos sólidos bilaterales de distribución azarosa, sin cambios significativos respecto a estudio previo en cuanto a tamaño y número de éstos. Superficie pleural y pericardio sin alteraciones. Corazón de tamaño normal. Grandes vasos mediastínicos de trayecto y calibre normales. Adenopatía hiliar derecha ha aumentado de tamaño, mide 22 x 40mm. Han aparecido linfonodos hiliares izquierdos, de hasta 8mm. Esqueleto torácico sin lesiones destructivas.

Impresión:
Adenopatía hiliar derecha de significativo mayor tamaño que estudio previo. Algunos linfonodos hiliares izquierdos de reciente aparición. Nódulos pulmonares bilaterales sin cambios respecto a examen anterior.